Tomografía computada de tórax
Descripción de hallazgos: Tráquea y bronquios fuentes de trayecto y calibre conservado, permeables. No se observan adenopatías mediastínicas, hiliares ni axilares. Corazón de tamaño conservado. Aorta torácica de trayecto y calibre normal, con pequeñas placas ateromatosas calcificadas en el cayado. Distal al origen de arteria subclavia izquierda, se observa arteria subclavia derecha aberrante, que alcanza un diámetro de 15 mm. Restantes ramas del tronco aórtico presentan normal configuración. Volúmenes pulmonares normales, sin identificarse nódulos, masas intraparenquimatosas ni focos de consolidación. Pequeña opacidad en vidrio esmerilado de aspecto inespecífico en el segmento apical del lóbulo superior derecho. Superficies pleurales de contornos regulares, sin signos de derrame pleural. El estudio en ventana ósea no demuestra lesiones Incidentalmente se identifica nódulo tiroídeo en lóbulo derecho, que mide 8 mm.